TC DE TÓRAX
DESCRIPCIÓN DE HALLAZGOS: Tráquea y bronquios permeables, de calibre conservado. Parénquima pulmonar de estructura normal, sin focos de condensación ni nódulos sospechosos. No se observa derrame pleural. Grandes vasos de trayecto y calibre conservado. Placa de calcio en la pared aórtica y arterias coronarias. Corazón de tamaño normal. Linfonodos hiliares y mediastínicos normales. Lesiones del estirpe lipomatosa en la región subescapular e infra-espinosa derecha.
IMPRESIÓN: Examen sin hallazgos sugerentes de diseminación secundaria en el tórax.